DESCRIPCIÓN DE HALLAZGOS: Pulmones hipoinsuflados. Traquea y bronquios principales permeables. No se observa condensación ni nódulos pulmonares. Opacidades reticulares y bandas parenquimatosas bibasales. Placas pleurales calcificadas en la cara diafragmática y en la pared posteroinfertior derecha. Leve derrame pleural izquierdo. Corazón levemente aumentado de tamaño. Pericardio sin alteraciones. Grandes vasos mediastínicos de calibre normal. El tronco de la arteria pulmonar mide 28 mm. Algunas placas de ateroma calcificadas en aorta torácica y arterias coronarias. No se identifica linfonodos mediastínicos aumentados de tamaño. Linfonodo hiliar izquierdo calcificado. No se observa lesiones óseas destructivas.
IMPRESIÓN: Sin hallazgos sospechosos de un foco infeccioso pulmonar. Placas pleurales derechas. Derrame pleural izquierdo marginal. Leve cardiomegalia. Ateroesclerosis aórtocoronaria.